Tomografía computada de tórax
Descripción de hallazgos: Árbol traqueo-bronquial principal permeable. Pulmones adecuadamente insuflados. No se observan imágenes de condensación. Nódulo de 3 mm en LSI (img 22). No se observan linfonodos mediastínicos aumentados de tamaño. Corazón de tamaño normal. Grandes vasos mediastínicos de trayecto y calibre normal. Ateromatosis con calcificaciones aisladas de aorta torácica. Superficies pleurales y pericárdica sin alteraciones. Leves cambios degenerativos de la columna dorsal.
Impresión: Diminuto nódulo pulmonar de naturaleza indeterminada. Ateromatosis aortica.